Hallazgos: Vía aérea principal permeable, con secreciones en el lumen de la tráquea y bronquio fuente derecho. Tubo traqueal a 53 mm de la carina. Engrosamiento difuso las paredes bronquiales. Adecuados volúmenes pulmonares. No se observa focos de condensación. Nódulo sólido de 4 mm en el segmento posterior del lóbulo superior derecho (imagen 99) Leve enfisema pulmonar paraseptal y centroacinar. No se observa derrame pleural. Atelectasias bibasales. Grandes vasos mediastínicos permeables y de calibre conservado. Placas de ateroma hipodensas parietales aórticas, de superficie ulcerada en el arco. Corazón de tamaño normal, no se observa derrame pericárdico. No se observa adenopatías. Catéter yugular derecho con extremo distal en vena cava superior. Sonda enteral avanzada a estómago. No se observa lesiones óseas de carácter agresivo.
Impresión: Leve enfisema pulmonar. Pequeño nódulo pulmonar de lóbulo superior derecho, de naturaleza indeterminada. Ateromatosis aórtica.